Hallazgos: Árbol traqueo-bronquial principal permeable. Bronquio traqueal para el lóbulo superior derecho como variante anatómica. Atelectasias subsegmentarias bibasales. No se observa imágenes de condensación ni nódulos sospechosos. Superficies pleurales y pericardio sin alteraciones. No se observa derrame pleural ni neumotórax. Corazón de tamaño normal. Arteria pulmonar de calibre normal. No se observa adenopatías mediastínicas. Tiroides aumentada de tamaño en forma difusa. Hígado de forma, tamaño y densidad normales, sin lesiones focales. Venas hepáticas y vena porta de calibre normal, permeables. Vía biliar de calibre normal. Vesícula biliar moderadamente distendida, de pared fina. Páncreas, bazo y glándulas suprarrenales de forma y tamaño normal. Riñones bien posicionados, son de forma, tamaño y grosor parenquimatoso conservados. No se observan signos de nefrolitiasis, hidronefrosis ni colecciones peri renales. Uréteres de trayecto y calibre normal, sin cálculos. Vejiga distendida, de pared fina y contenido homogéneo, sin cálculos. Útero de forma y tamaño normal. Quiste anexial izquierdo de 67 mm, de aspecto simple. Estómago poco distendido. Intestino delgado y colon de calibre normal. Apéndice vermiforme sin alteraciones. Aorta y vena cava permeables, de calibre normal. Escasas placas parietales aorticas calcificadas. No se observa adenopatías retroperitoneales ni líquido peritoneal. Vértebra de transición lumbosacra, que denominaremos L5. Fractura de apófisis transversas izquierdas desde L1 a L4.
Impresión diagnóstica: Fractura de apófisis transversas izquierdas desde L1 a L4. Atelectasias subsegmentarias bibasales. Quiste anexial izquierdo, de aspecto simple. Podría corresponder a un quiste funcional. Ateromatosis aortica leve. Bocio difuso.